Hallazgos: Se obtiene adecuada concentración de contraste en arteria pulmonar. No se evidencian defectos de llene en tronco de la pulmonar ni sus ramas. Árbol traqueo-bronquial principal permeable. Pulmones bien insuflados, sin sombras de condensación ni nódulos, con extenso enfisema paraseptal que predomina en lóbulos superiores. No se observa derrame pleural. Aorta permeable con algunas placas calcificadas en el cayado, sin evidencias de disección. Arteria pulmonares aumentada de calibre a nivel del tronco, permeables en relacion a ramas principales y segmentarias sin evidencias de TEP No se observa linfonodos mediastínicos aumentados de tamaño. Corazón aumentado de tamaño
Impresión: Extenso Enfisema paraseptal. Aumento de calibre de arteria pulmonar probablemente secundario a hipertensión pulmonar. Cardiomegalia